TC de tórax

Descripción de hallazgos:
Tráquea y bronquios principales permeables. No se identifica imagen de condensación ni nódulos sospechosos. Nódulos sólidos parcialmente calcificados de 9 mm en el segmento basal anterior del lóbulo inferior derecho (imagen 240) y de 6 mm en el segmento superior del lóbulo inferior derecho (imagen 152), de aspecto no agresivo. Atelectasias cicatriciales en lóbulo medio y lóbulo inferior izquierdo. Mínimo enfisema centrolobulillar. Superficie pleural sin alteraciones. Corazón de tamaño normal. Grandes vasos mediastínicos de trayecto y calibre conservado. Ateromatosis aórtica y de vasos supraaórticos. En las ramas de la arteria pulmonar para los segmentos basales posterior y lateral del lóbulo inferior derecho y en basal lateral del lóbulo inferior izquierdo se observa pequeñas imágenes hipodensas lineales, algunas excéntricas. Esto se asocia a arterias bronquiales dilatadas hasta 3 mm. Tronco de la arteria pulmonar de 28 mm de diámetro. No se identifica linfonodos mediastínicos aumentado de tamaño. Linfonodo paratraqueal derecho y subcarinal calcificados. Esqueleto torácico sin lesiones traumáticas ni destructivas.

Impresión:
Examen sin evidencia de metástasis torácica. Signos sugerentes de tromboembolismo pulmonar crónico segmentario de lóbulos inferiores. Ateromatosis aórtica y de vasos supraaórticos.